HALLAZGOS: Árbol traqueo-bronquial principal permeable. Los nódulos pulmonares sólidos descritos en estudio previo no han variado de tamaño. Tampoco han aparecido nuevos nódulos. Las áreas de vidrio esmerilado parcheado de predominio basal y a izquierda, con algunas bronquiectasias por tracción y bandas parenquimatosas muestran discreta disminución de densidad aunque similar distribución. No se observa panal. Algunos cambios actínicos en la región anterior del lóbulo superior izquierdo. No se observa linfonodos mediastinicos mayores de 10 mm. Superficies pleurales y pericardio sin alteraciones. Grandes vasos mediastínicos de trayecto y calibre normal. Ateromatosis aórtica y de vasos supraaórticos. Corazón de tamaño normal. Esqueleto torácico sin lesiones traumáticas ni destructivas. Nódulos tiroideos hipodensos bilaterales, sin cambios de tamaño. Tornillo en cabeza humeral derecha y clips metálicos en mama izquierda.
IMPRESIÓN: Nódulos pulmonares naturaleza indeterminada, estables. Enfermedad pulmonar intersticial, inespecífica. Ateromatosis aórtica y de vasos supraaórticos. Nódulos tiroideos.